Tomografía computada de tórax

Hallazgos:
Vía aérea traqueo-bronquial principal permeable. Opacidades reticulares periféricas bilaterales, con distribución en gradiente ápico-dorsal, asociado a la presencia de bronquiectasias y bronquiolectasias por tracción. En el segmento anterior del lóbulo superior derecho se identifica un nódulo sólido de 5 mm. En el segmento posterior del lóbulo superior derecho se identifica un nódulo sólido de 10 mm. En el segmento lateral del lóbulo medio hacia la periferia se identifica un nódulo sólido de 9 mm. En el segmento basal lateral del lóbulo inferior derecho se identifica un nódulo sólido subpleural hacia la periferia de 10 mm. Leve aumento de tamaño del corazón. Pericardio sin alteraciones. Leve aumento de calibre del tronco de la arteria pulmonar, mide 31 mm. Algunas placas de ateroma en aorta torácica, tronco braquiocefálico, y arteria descendente anterior. Linfonodos paratraqueales inferiores aumentados de tamaño, miden hasta 11 mm. Se observa linfonodos paratraqueal inferior y subaórtico aumentado de tamaño, que miden hasta 20 mm. No se observa derrame pleural. Se identifica un trozo de drenaje que comunica el segmento VI hepático con el lumen del colon. Leve dilatación de la vía biliar extrahepática, mide hasta 9 mm. Esqueleto de características conservadas.

Impresión:
Enfermedad pulmonar difusa con elementos de fibrosis, con patrón posible UIP. Nódulo pulmonar sólido en el segmento posterior del lóbulo superior derecho, de naturaleza indeterminada. Los restantes nodulos adosados a la superficie pleural impresionan como linfonodos intrapulmonares. Leve aumento de tamaño cardíaco. Adenopatías mediastínicas paratraqueales inferiores y subaórticas. Cuerpo extraño comunicando lumen colonico con parénquima del lóbulo hepatico derecho. Moderada dilatación de la vía biliar extrahepática, sin un factor obstructivo en este examen.